Tomografía computada de tórax

Hallazgos:
Válvula aórtica tricúspide. La aorta torácica de calibre conservado. La aorta ascendente mide 30 mm, el cayado 26 mm en la aorta descendente proximal 28 mm. Placas de ateroma complejas en la aorta descendente. En el tercio medio de la aorta descendente se observa una placa de ateroma con un trombo asociado de 10 mm de grosor que se proyecta al lumen. En el arco aórtico y segmentos restantes de la aorta descendente se observa ateromatosis calcificada y no calcificada. No se observan aneurismas, disección ni hematomas murales. Tronco de la arteria pulmonar de 20 mm de diámetro. Corazón de tamaño normal. Calcificaciones en el territorio coronario izquierdo. No se observa derrame pericárdico. Linfonodos mediastínicos de tamaño normal. Árbol traqueo-bronquial principal permeable. Pulmones sin focos de condensación ni nódulos de aspecto sospechoso. Opacidades reticulares en el aspecto posterior del LII, de aspecto hipoventilatorio. Atelectasia subsegmentaria en la língula. No se observa derrame pleural. Esqueleto torácico sin lesiones de aspecto agresivo.

Impresión diagnóstica:
Placas de ateroma complejas en la aorta descendente, una de ellas con un trombo asociado. Ateromatosis aórtica y del territorio coronario izquierdo.